INFORME DE TC DE TÓRAX
DESCRIPCIÓN DE HALLAZGOS: Árbol tráqueo-bronquial principal permeable. No se observan imágenes de condensación ni nódulos pulmonares mayores de 5 mm. Superficie pleural y pericardio sin alteraciones. Distancia mínima del pericardio a la superficie posterior del esternón de 3 mm. Corazón de tamaño normal. Gruesas calcificaciones en el plano valvular aórtico y escasas en porción sinusal. Grandes vasos mediastínicos de trayecto y calibre conservado. Aorta ascendente mide 34 mm de diámetro máximo, no identificando placas calcificadas en porción ascendente. Escasas placas cálcicas en el arco aórtico y en el origen de la arteria subclavia izquierda. No se observan adenopatías mediastínicas. Esqueleto torácico sin evidencia de lesión traumática o infiltrativa. Imagen en bacinete vesícular sugerente de litiasis. Aneurisma calcificado esplénico.
IMPRESIÓN DIAGNÓSTICA: Enfermedad cálcica valvular aórtica. Mínima ateromatosis del arco aórtico y del origen de la arteria subclavia izquierda.